Tomografía computada de tórax

Hallazgos:
Artefacto de movimiento respiratorio, que limita parcialmente la evaluación del examen. Árbol traqueobronquial principal permeable. Extensas áreas parcheadas tanto peribroncovasculares como periféricas de vidrio esmerilado que predominan en lóbulos superiores y regiones medias, mayores a derecha, que se acompañan de focos de condensación parcheados en el lóbulo superior derecho y de morfología nodular peribroncovasculares en el lóbulo superior izquierdo. El pulmón respetado impresiona cercano al 25% del parénquima. Leve enfisema pulmonar paraseptal. No se observa derrame pleural ni neumotórax. Corazón de tamaño normal. Grandes vasos mediastínicos de calibre normal. No se observan linfonodos mediastínicos aumentados de tamaño. Esqueleto torácico sin lesiones de aspecto agresivo.

Impresión:
Neumonía multifocal extensa. Hallazgos imagenológicos inespecíficos para neumonía COVID 19, por lo que se debe incluir éste y otros diagnósticos diferenciales. Enfisema pulmonar.